TC de tórax

Descripción de hallazgos:
La aorta torácica de calibre en el límite superior, mide hasta 3 cm. Presenta algunas placas ateromatosas parcialmente calcificadas a nivel del cayado aórtico. No se observan imágenes sugerentes de disección. Arterias pulmonar permeable, de calibre normal a nivel su tronco principal, sin imágenes endoluminaes sugerentes de trombos en este estudio. Grandes vasos mediastínicos de configuración habitual. Algunos linfonodos mediastínicos de tamaño dentro de rangos normales. Arbol traqueo bronquial principal permeable, de calibre normal. Pulmones adecuadamente insuflados, con algunas blandas lineales atelectásicas bibasales. Nodulo de contorno irregular de 6 mm de diámetro en el segmento apico posterior del lóbulo superior izquierdo. En el segmento lateral del lóbulo medio se observa una imagen nodular de 9 mm de contornos bien definidos. Nodulo paracisural de 5 mm en el segmento basal anteromedial del lóbulo inferior izquierdo. No se observa focos de condensación pulmonar. No hay evidencias de derrame pleural ni neumotórax. Corazón de tamaño normal. Calcificaciones en arterias caronarias.

Impresión:
Aorta torácica de calibre en límite superior, con placas ateromatosas parcialmente calcificadas. Nodulos pulmonares de naturaleza indeterminada. Calcificaciones de las arterias coronarias. Imagen hipodensa en relación al tercio inferior del lóbulo tiroideo derecho que se sugiere estudiar dirigidamente con ultrasonido.